TOMOGRAFÍA COMPUTADA DE TÓRAX

ANTECEDENTES:
Tabaquismo, Obs nódulo pulmonar de lóbulo superior derecho.

HALLAZGOS:
Vía aérea principal permeable, engrosada de forma difusa y algo irregular a nivel de la carina. No se observa focos de condensación ni nódulos pulmonares sospechosos. No se observa derrame pleural. Superficie pleural lisa. Grandes vasos mediastínicos de calibre conservado. Escasas calcificaciones parietales aórticas. Corazón de tamaño normal. No se observa adenopatías mediastínicas ni hiliares. Las imágenes pseudonodulares descritas en el hemitórax derecho en radiografía de tórax de agosto de 2017 corresponden a callos óseos en formación por fracturas del 4to, 5to y 6to arcos costales anteriores derechos, asociadas a leve aumento volumen de las partes blandas adyacentes. No se observa lesiones óseas infiltrativas. Cambios degenerativos discales y vertebrales multisegmentarios.

IMPRESIÓN:
Ateromatosis aórtica. Fracturas costales derechas con signos de consolidación en evolución.